Tomografía computada de tórax
Descripción de hallazgos: Leve elevación del hemidiafragma izquierdo. Árbol traqueo-bronquial principal permeable. Atelectasias bibasales subsegmentarias. No se identifica imágenes de condensación. No se observa nódulos mayores de 5 mm. Superficies pleurales y pericardio sin alteraciones. Corazón de tamaño levemente aumentado, por crecimiento de la aurícula izquierda. Grandes vasos mediastínicos de trayecto normales. Tronco de la arteria pulmonar aumentado de calibre, mide 32 mm de diámetro. Escasa ateromatosis calcifica aórticos. No se observa linfonodos mediastínicos aumentados de tamaño. Esqueleto torácico sin lesiones traumáticas ni infiltrativas evidentes. Pequeño nódulo hipodenso tiroideo derecho.
Impresión: Aumento del calibre de la arteria pulmonar. Mínima ateromatosis cálcica aortica. Leve dilatación de aurícula izquierda.